TC de tórax

Descripción de hallazgos:
Árbol traqueo bronquial principal permeable. En el parénquima pulmonar se demuestra un nódulo no calcificado, de forma algo irregular, que mide 5.8 mm y está ubicado en el segmento apical del lóbulo superior derecho. No observo otros nódulos pulmonares. En el mediastino no se advierte adenopatías, las estructuras vasculares mediastínicas presentan calibre normal, la aorta es tortuosa y presenta calcificaciones parietales. Corazón de tamaño normal. Derrame pericárdico laminar anterior. No observo derrame pleural.

Impresión:
Nódulo pulmonar del lóbulo superior derecho, de aspecto tomográfico indeterminado. Leve derrame pericárdico. Ateromatosis cálcica de la aorta.